Informe de TC de tórax

Hallazgos:
Árbol traqueo bronquial principal permeable. Tubo endrotraqueal ubicado a 15 mm de la carina. Escasas secreciones alrededor del tubo. Múltiples focos de relleno alveolar bilaterales parcheados, no cavitados, confluentes en los segmentos posteriores de las bases, a nivel del LID. Esta condensación presenta áreas hipodensas, lo que se asocia a un defecto de llene que se extienden desde la rama lobar para lóbulo inferior hasta las segmentarias compatible con tromboembolismo, en este estudio no angiográfico no se reconoce otros defectos en las ramas de la arteria pulmonar. Derrame pleural bilateral, leve a derecha, laminar a izquierda. Pericardio sin alteraciones. Grandes vasos mediastínicos de calibre y trayecto normales. Corazón de tamaño levemente aumentado, con relación de diámetro entre VD y VI mayor 1. Linfonodos subcarinales e hiliares izquierdos de hasta 10 mm. Resto de linfonodos mediastínicos aumentados en número, de tamaño normal. Catéter venoso central subclavio izquierdo con extremo distal en vena cava superior. Dos sondas enterales con extremos distales en la segunda porción del duodeno. No se observan lesiones óseas traumáticas ni destructivas en el esqueleto toráxico.

Impresión:
Tromboembolismo pulmonar, signos de sobrecarga de VD. Patrón de relleno alveolar multifocal, compatible con neumonía. Leve derrame pleural derecho, laminar izquierdo. Adenopatías subcarinales e hiliares izquierdas.